Informe de TC de tórax
Hallazgos: Árbol tráqueo-bronquial principal permeable. Se confirma compromiso pulmonar difuso. El patrón corresponde a áreas de panalización, bronquiectasias por tracción, con opacidades reticulares y signos de atrapamiento aéreo. La distribución es predominante en lóbulos superiores, siendo tanto central como periférica. Grandes vasos mediastínicos de trayecto y calibre normal. No se observa enfisema, ni nódulos pulmonares. No se observa derrame pleural. No se observa linfonodos mediastínicos aumentados de tamaño. Corazón de tamaño normal. Incidentalmente se observa lesión cervical redondeada, que mide 23 x 16 mm, posterior a la porción inferior del lóbulo tiroídeo derecho, que desplaza levemente la traquea a izquierda.
Impresión: Enfermedad pulmonar difusa con abundante fibrosis. La presencia de atrapamiento aéreo sugiere Neumonitis por hipersensibilidad. Lesión cervical redondeada, que de probable origen tiroídeo, complementar con ecografía.